Informe de TC de tórax
Hallazgos: Traquea y bronquios permeables, de calibre normal. Parénquima pulmonar de estructura normal, sin focos de condensación ni nódulos. Superficies pleurales normales. Grandes vasos de trayecto y calibre conservado. Corazón de tamaño normal. Leve cantidad de líquido pericárdico. Linfonodos hiliares y mediastínicos de tamaño normal. Ascenso gástrico retroesternal, de aspecto normal.
Impresión diagnóstica: Ca de esófago operado. Ascenso gástrico. No se observan signos de diseminación intratorácica.